TC de tórax
Descripción de hallazgos: Tubo endotraqueal bien situado. Árbol traqueo-bronquial principal permeable. Pulmones moderadamente insuflados, sin nódulos sospechosos, con condensación atelectasica bilateral los segmentos basales posteriores. Pequeños focos de densidad en vidrio esmerilado en la periferia del lóbulo medio, de aspecto inespecífico. Mínima cantidad de líquido pericárdico y pleural bilateral. Superficies pleurales y pericardio sin alteraciones. Corazón de tamaño normal. Grandes vasos mediastínicos de trayecto y calibre normales. No se observan linfonodos mediastínicos aumentados de tamaño. Esqueleto torácico sin lesiones. Nódulo calcificado de 19mm en mama derecha.
Impresión: Condensación atelectasica de lóbulos inferiores. Pequeños focos de densidad en vidrio esmerilado en la periferia del lóbulo medio, de aspecto inespecífico.